Informe de TC de tórax

Hallazgos:
Se obtiene contraste adecuado de la arteria pulmonar y sus ramas. No se observa defecto de llene sugerente de trombo. Tronco de la arteria pulmonar de calibre normal. Cámaras cardiacas de tamaño normal. Relación ventrículo derecho - ventrículo izquierdo menor a uno. Derrame pleural laminar a derecha. Fracturas costales a derecha.

Impresión:
Examen negativo para tromboembolismo pulmonar. Fracturas costales a derecha.